Informe de TC de tórax
Hallazgos: Árbol traqueo-bronquial principal permeable. Parénquima pulmonar de volumen y arquitectura conservados sin evidencia de enfermedad intersticial. No se observan imágenes de condensación ni nódulos mayores a 4 mm. Superficies pleurales y pericardio sin alteraciones. Corazón de tamaño normal. Aorta y tronco arteria pulmonar de calibre normal. La aorta torácica no presenta alteraciones parietales, áreas de estenosis ni dilataciones. En el segmento visible de la aorta abdominal se aprecia tronco celíaco, arteria mesentérica superior proximal, y ambas arterias renales, de características normales. Tronco bovino como variante anatómica. Marcada disminución de calibre de los vasos supra-aórticos: estenosis filiforme del tronco braquiocefálico derecho, y de la carótida común izquierda, y oclusión de la arteria subclavia izquierda, sin cambios significativos. Se observa vasos arteriales colaterales provenientes de intercostales, que se ramifican en musculatura paravertebral, y de la pared torácica posterior, confluyendo hacia los vasos del cuello distales, nótese una gruesa rama colateral periescapular izquierda para la arteria subclavia izquierda. No se observan linfonodos mediastínicos aumentados de tamaño. Esqueleto torácico sin lesiones traumáticas ni infiltrativas evidentes.
Impresión: Examen sin hallazgos patologicos pulmonares. Estenosis filiforme de tronco bovino, ambas carótidas y oclusión de la arteria subclavia izquierda, con amplio flujo colateral, sin cambios respecto a estudio previo.